TOMOGRAFÍA COMPUTADA DE TÓRAX
HALLAZGOS: Vía aérea principal permeable No se observan imágenes de condensación. Atelectasias subsegmentarias en lóbulos inferiores y lóbulo medio. Imagen quística de 10 mm en el segmento basal posterior del lóbulo inferior izquierdo, sin cambios. No se observa derrame pleural ni neumotórax. Ascenso del hemidiafragma izquierdo. Grandes vasos mediastínicos de trayecto y calibre normales. Corazón de tamaño conservado. Linfonodos mediastínicos hiliares de tamaño normal.
IMPRESIÓN DIAGNÓSTICA: Examen sin evidencias de diseminación intratorácica de enfermedad de base.